Hallazgos: Árbol traqueo-bronquial principal permeable. No se observan focos de condensación ni nódulos sospechosos. Superficies pleurales y pericardio sin alteraciones. Corazón de tamaño normal. Ateromatosis cálcica de arterias coronarias. Grandes vasos mediastínicos de trayecto y calibre normales. Calcificaciones parietales de la aorta torácica. No se observan linfonodos mediastínicos aumentados de tamaño. Esqueleto torácico sin lesiones óseas de aspecto agresivo. Cambios degenerativos de columna dorsal.
Impresión: Estudio sin evidencias de diseminación secundaria. Ateromatosis aorto-coronaria.